TC de tórax

Hallazgos:
Estudio con importantes artefactos por movimiento respiratorio. Arteria pulmonar de tamaño límite (3 cm). Aorta torácica de calibre conservado con placas calcificadas en el arco, y calcificaciones de los velos valvulares lo que es sugerente de estenosis. Corazón aumentado de tamaño con dilatación de cavidades izquierdas, aurícula izquierda con acentuada dilatación sin evidencia de trombos cavitarios. Pericardio fino, sin derrame. No hay derrame pleural. Tráquea y bronquios principales permeables. Valoración del parénquima pulmonar limitado por artefacto de movimiento, en estas condiciones se reconoce una cicatriz parenquimatosa retráctil en el lóbulo superior derecho y opacidades parcheadas en ambos lóbulos inferiores posiblemente hipoventilatorias, no se reconocen masas o áreas de franca consolidación. Cambios degenerativos de la columna dorsal sin lesiones óseas sospechosas.

Impresión:
Signos de estenosis valvular de la aorta. Cardiomegalia, dilatación de cavidades izquierdas, signos de hipertensión pulmonar.